Hallazgos: Examen técnicamente adecuado, con buena opacificación de la arteria pulmonar y sus ramas. Se observan defectos de llene en el árbol arterial pulmonar compatibles con trombos a nivel de la arteria para el lóbulo superior derecho y de la língula Tronco de la arteria pulmonar de 31 mm de diámetro. Crecimiento auricular derecho, relación VD/VI < 1. Grandes vasos mediastínicos sin alteraciones. No se observan linfonodos mediastínicos aumentados de tamaño. Pericardio sin alteraciones. Derrame pleural laminar bilateral, algo mayor a derecha asociado a foco de condensación atelactásico basal derecho. Árbol traqueo-bronquial principal permeable. Pulmones adecuadamente insuflados. Bronquiectasias subpleurales en el segmento apical izquierdo. Esqueleto torácico sin lesiones.
Impresión: Tromboembolismo pulmonar agudo en arteria para el lóbulo superior derecho y língula. Signos de hipertensión pulmonar. Derrame pleural laminar bilateral. Bronquiectasias apicales izquierdas.